Tomografía computada de tórax
Descripción de hallazgos: Opacidades reticulares periféricas en ambos lóbulos inferiores, asociado a áreas quísticas e incipientes bronquiolo ectasias. Densidad lineal del lóbulo superior derecho, de aspecto residual. Nódulo pulmonar de 6 mm en el segmento anterior del lóbulo superior derecho. Nódulo de 5 mm en el segmento lateral del lóbulo medio. Nodulo de 6 mm en el segmento basal lateral del lobulo inferior derecho. Nódulo de 6 mm en el segmento basal posterior izquierdo. Nodulo de 3 mm en el segmento lingular superior. Nódulo de 2 mm en el segmento inferior de la língula. No se observa neumotórax ni derrame pleural. Corazón de tamaño normal. Ateromatosis cálcica del cayado aórtico y coronaria izquierda. Linfonodos mediastinicos precarinales discretamente aumentados de tamaño. Incidentalmente se observa leve dilatación de la vía biliar extrahepatica, sin un factor obstructivo evidente. Lesión nodular renal izquierda de 10 mm, espontáneamente densa, que probablemente corresponda a un quiste con contenido. Divertículos de colon. Granulomas esplénicos calcificados, sin cambios respecto a tomografía computada de abdomen previa.
Impresión: Nódulos pulmonares bilaterales, de naturaleza indeterminada. Los hallazgos descritos en el parénquima pulmonar impresionan corresponder a una enfermedad pulmonar intersticial difusa, con signos de fibrosis incipiente. Ateromatosis cálcica coronaria y aórtica..